TC de tórax
Descripción de hallazgos: Árbol traqueo-bronquial permeable. No se observa focos de condensación. Engrosamiento septal liso bilateral difuso, además de algunos focos tenues de vidrio esmerilado mayor en lóbulos superiores. No se observan nódulos sospechosos. Derrame pleural bilateral moderado. Corazón aumentado de tamaño. Pericardio sin alteraciones. Gruesas calcificaciones de válvula aórtica y de arterias coronarias. Grandes vasos de calibre y trayecto conservados. Pequeñas calcificaciones en arco aórtico y aorta descendente Linfonodos paratraqueales inferior derecho e izquierdo de 10 mm. No se observa lesiones infiltrativas óseas.
Impresión diagnóstica: Signos de edema intersticial leve. Derrame pleural moderado. Mínima ateromatosis aortica y coronaria. Calcificaciones valvulares aorticas.